DESCRIPCIÓN DE HALLAZGOS: Árbol traqueal y bronquial principal derecho permeable. Masa pulmonar hiliar izquierda central, de mayor tamaño que en examen previo, que se extiende al mediastino medio, engloba la rama izquierda de la arteria pulmonar, no observándose representación de ramas arterias pulmonares izquierdas, excepto de la rama del segmento anterior del lóbulo superior. Contacta e infiltra también el pericardio izquierdo, hallazgos que es más evidente que en examen previo. Se observa además invasión tumoral de la vena pulmonar superior izquierda insinuándose en la aurícula. Se ha hecho evidente un compromiso neoplásico difuso del árbol bronquial izquierdo, el cual se observa de pared engrosada y parcialmente permeable. Las cavitaciones descritas en el examen anterior, en el LII, se encuentran de tamaño similar, pero de pared más engrosada, observándose en una de ellas un nivel liquido. En este control destaca la aparición de múltiples opacidades nodulares en vidrio esmerilado, mucho más marcadas en el LII y focos mal definidos de relleno alveolar a este mismo lado. Esto se asocia a un engrosamiento reticular no evidente en el examen anterior sugerente de linfangitis carcinomatosa. La pleura izquierda se encuentra engrosada en mayor magnitud al examen previo. Nódulo pulmonar en LSD de 5mm, sin cambios. Extenso enfisema pulmonar centrolobulillar y paraseptal bilateral, con bulas. No se observa derrame pleural. Linfonodos mediastínicos prevasculares, paratraqueales y retrocrurales bilaterales de hasta 7mm, sin cambios. Corazón de tamaño normal con derrame pericárdico, de leve mayor cuantía a examen previo.
IMPRESIÓN: Progresión del compromiso tumoral pulmonar izquierdo respecto a examen previo, asociado signos de linfangitis carcinomatosa y extenso compromiso bronquial, mediastínico y pleural. Nódulos cavitados en LII con signos de sobreinfección. Opacidades parenquimatosas nodulares y condensativas bilaterales, mayores en el LII que si bien están en el contexto de diseminación neoplásica, considerar un cuadro inflamatorio infeccioso sobreagregado. Derrame pericárdico de leve mayor cuantía que en examen previo. Enfisema pulmonar difuso.